TC DE TÓRAX

HALLAZGOS:
Árbol traqueo-bronquial principal permeable. No se identifican imágenes de condensación. Nódulos cisurales derechos (imágenes 103 y 144), con aspecto de linfonodos intrapulmonares, sin cambios. Nódulos subpleurales sólidos basales izquierdos (imágenes 206 y 217), de hasta 6 mm, permanecen sin cambios. Pleura y pericardio sin alteraciones, en particular, no se observa derrame. Aorta torácica de trayecto y calibre conservado. Tronco de la arteria pulmonar de calibre normal, mide 27 mm. Corazón de tamaño normal. No se observan adenopatías hiliares o mediastínicas. Estructura ósea sin lesiones destructivas o infiltrativas.

IMPRESIÓN:
Pequeños nódulos pulmonares, estables.